Tomografía computada de tórax
Hallazgos: Arteria pulmonar adecuadamente contrastada, de calibre normal, a nivel del tronco mide 23 mm y alcanza una densidad de 480 UH. No se observan defectos de llene sugerentes de tromboembolismo pulmonar. Aorta permeable de calibre conservado. Corazón de tamaño normal. No se observan adenopatías mediastínicas. Tráquea y bronquios principales permeables. No se observa focos de condensación ni masas pulmonares. No se observa derrame pleural.
Impresión: Examen sin hallazgos patológicos.